Descripción de hallazgos: Árbol tráqueo-bronquial principal permeable. Cicatriz apical derecha. Lesión espontáneamente hiperdensa pleural bien definida en relación con el lóbulo superior derecho de 10 cm de diámetro mayor, de contenido homogéneo, la que desplaza bronquios segmentarios y subsegmentarios apicales y posteriores y estructuras vasculares adyacentes. Pequeña burbuja en la región medial. Se observa engrosamiento pleural adyacente, en la base del hemitórax y discreta cantidad de derrame. Con uso de contraste no se observa realce. Grandes vasos mediastínicos de trayecto y calibre normales. Calcificaciones parietales aorticas y de arterias coronarias. No se observa linfonodos mediastínicos aumentados de tamaño. Corazón de tamaño normal. Fracturas costales bilaterales, algunas con signos de consolidación en evolución. Fractura por aplastamiento del cuerpo vertebral de T12.
Impresión: Colección pleural derecha sospechosa de un hemotórax loculado. Fracturas costales y del cuerpo vertebral de T12. Ateromatosis aortica y coronaria.